Hallazgos: Tráquea y bronquios principales permeables. Opacidades en vidrio esmerilado bilaterales con patrón en mosaico, sin hallazgos de atrapamiento aéreo. Retículo subpleural basal posterior derecho. No se observan focos de condensación ni nódulos mayores de 5 mm. No se identifica derrame pleural. Corazón de tamaño normal. Pericardio sin alteraciones. Tronco de la arteria pulmonar de 33 mm de diámetro. Aorta de calibre conservado. Ateromatosis parcialmente calcificada coronaria, aórtica y del origen de los vasos supraaórticos. Como variante anatómica se identifica tronco común entre el tronco braquicefálico y la carótida izquierda. No se identifican linfonodos mediatínicos mayores de 10 mm. No se identifican lesiones óseas traumáticas ni destructivas.
Impresión: Opacidades en vidrio esmerilado bilaterales que en contexto agudo sugieren cambios inflamatorios y en contexto crónico una enfermedad intersticial. Dilatación del tronco de la arteria pulmonar. Ateromatosis aortocoronaria.